TC de tórax

Hallazgos:
Árbol traqueo-bronquial principal permeable. No se observan focos de condensación. Compromiso pulmonar difuso caracterizado por presencia de opacidades reticulares y persistencia de vidrio esmerilado bilateral. Se observa algunas bronquiectasias por tracción similares a estudio previo. Sin panalización. Imágenes de broncoceles y bronquiectasias en el lóbulo superior e inferior derecho sin cambios. Superficies pleurales y pericardio sin alteraciones. Corazón de tamaño normal. Grandes vasos mediastínicos de trayecto y calibre normales. Tronco de arteria pulmonar mide 34 mm. Ateromatosis calcificada en arco aórtico. Linfonodo paratraqueal bajo de 9 mm. Esqueleto torácico sin lesiones infiltrativas ni destructivas. Leve espondilosis dorsal.

Impresión diagnóstica:
Enfermedad pulmonar difusa con componente de fibrosis estable. Broncoceles y bronquiectasias derechas. Ateromatosis cálcica aórtica. Dilatación de arteria pulmonar.